TC de tórax
Descripción de hallazgos: Corazón y vasos del mediastino de calibre y trayecto normal, no se demostró adenopatías mediastínicas. Vía aérea central permeable, sin lesiones luminales. Pulmones adecuadamente insuflados, sin imágenes de consolidación o nódulos. Superficies pleurales normales, no hay derrame pleural. Reservorio subcutáneo en pared torácica superior izquierda, extremo distal de catéter en vena cava superior. Calcificaciones del arco aórtico y tronco supraaórticos.
Impresión diagnóstica: Sin evidencias de diseminación torácica de primario conocido.